TC DE TÓRAX

DESCRIPCIÓN DE HALLAZGOS:
Separación de los cabos de la esternotomía en el manubrio y parte del cuerpo esternal de hasta 14 mm compatible con una dehiscencia. Falta de continuidad en la segunda y cuarta sutura esternal. Ocupando el área de la dehiscencia y extendiéndose hacia la región retroesternal se observa líquido a modo de colección de hasta 20 UH, alargada y siguiendo el recorrido de la dehiscencia, que en la región superior se extiende más superficial hacia la superficie cutánea. No se observa gas en el mediastino. Aumento de densidad del tejido adiposo mediastínico, postquirúrgico. Corazón de morfología normal con la válvula aórtica protésica bien situada. Moderado derrame pericárdico con un grosor de hasta 20 mm en la región apical. Su densidad es baja, en rango líquido, no mayor de 20 UH. Aorta torácica y arteria pulmonar de calibre conservado. No se observan adenopatías mediastínicas. Tráquea y bronquios permeables. Leve derrame pleural bilateral mayor izquierda y atelectasia en el lóbulo inferior izquierdo. No se observan focos de condensación o neumotórax.

IMPRESIÓN:
Dehiscencia de la esternotomía que compromete el manubrio y parte del cuerpo esternal. Colección retroesternal. Moderado derrame pericárdico. Derrame pleural bilateral leve y atelectasia en el lóbulo inferior izquierdo.